INFORME DE TC DE TÓRAX
HALLAZGOS: Examen técnicamente adecuado, con buena opacificación de la arteria pulmonar y sus ramas. No se observan defectos de llene en el árbol arterial pulmonar compatibles con trombos. Tronco de la arteria pulmonar de 28 mm de diámetro. Cámaras cardiacas de tamaño conservado, con relación VD/VI < 1. Ateromatosis cálcica coronaria. Pericardio sin alteraciones. Grandes vasos mediastínicos sin alteraciones. Adenopatía hiliar derecha de 11 mm de diámetro en su eje menor. Leve derrame pleural derecho. Árbol traqueo-bronquial principal permeable. Condensación con broncograma aéreo que compromete todos los segmentos del lóbulo inferior derecho y en el lóbulo medio. atelectasias subsegmentarias basales izquierdas. Esqueleto torácico sin lesiones. Hígado presenta algunos cambios morfológicos de daño hepático crónico caracterizado por bordes nodulares y aumento del tamaño del lóbulo caudado y discreta atrofia del segmento medial del lóbulo hepático izquierdo.
IMPRESIÓN: Examen sin evidencias de tromboembolismo pulmonar. Condensación lobar inferior derecha y del lóbulo medio, asociada a leve derrame pleural ipsilateral. Adenopatía hiliar derecha de aspecto reactivo. Atelectasias subsegmentarias basales izquierdas. Ateromatosis cálcica coronaria. Signos de daño hepático crónico.